TOMOGRAFÍA COMPUTADA DE TÓRAX
HALLAZGOS: Examen técnicamente adecuado, con buena opacificación de la arteria pulmonar y sus ramas. No se observan defectos de llene en el árbol arterial pulmonar compatibles con trombos. Cámaras cardiacas de tamaño conservado, con relación VD/VI < 1. Tronco de la arteria pulmonar de 24 mm de diámetro. Resto de los grandes vasos mediastínicos de trayecto calibre normal. Ateromatosis parcialmente calcificada de la aorta y vasos supraaórticos. No se observan adenopatías mediastínicas. Vía aérea central permeable. Pulmones adecuadamente insuflados, focos de vidrio esmerilado de predominio periférico en todos los lóbulos pulmonares focos. Escasos focos de condensación y atelectasias subsegmentarias en ambos lóbulos inferiores. No identifico nódulos sospechosos. Leve derrame pleural bilateral algo mayor a izquierda, sin signos de loculación. No se identifica neumotórax. Tiroides aumentada de tamaño con extensión a mediastino, presenta múltiples nódulos hipodensos, dos de ellos calcificados. El de mayor tamaño en el lóbulo derecho, mide 24 mm. Esqueleto torácico sin lesiones de aspecto agresivo.
IMPRESIÓN DIAGNÓSTICA: Examen sin evidencias de tromboembolismo pulmonar. Hallazgos altamente sugerentes de neumonía COVID-19. Derrame pleural bilateral de leve cuantía . Bocio tiroideo con nódulos hipodensos, algunos calcificados. Se caracterizacion resuelto cuadro actual.